TC de tórax
Hallazgos: Arbol tráqueo bronquial principal permeable. Persisten las opacidades en vidrio esmerilado y las imágenes quísticas pulmonares bilaterales sin cambios con respecto a examen previo. Enfisema centrolobulillar leve de predominio en lóbulos superiores. No se observa derrame pleural ni neumotórax. Aorta de calibre normal. El tronco de la arteria pulmonar mide 32 mm. Corazón de tamaño normal. No se observa derrame pericárdico. Linfonodos mediastínicos, supraclaviculares y axilares bilaterales impresionan estables en tamaño con respecto a examen previo.
Impresión: Compromiso pulmonar bilateral caracterizado por vidrio esmerilado y quistes, sin cambios respecto a estudios previos. Adenopatías mediastínicas y axilares estables en tamaño. Leve enfisema pulmonar.